TC de tórax

Descripción de hallazgos:
Tráquea y bronquios principales permeables. Pulmones adecuadamente insuflados. No se observan focos de condensación. En el segmento posterior del lóbulo superior derecho se observa nódulo de 6 mm (Imagen 50). En el segmento lateral del lóbulo medio se observa nódulo pulmonar de 4 mm (Imagen 99). Nódulo de 3 mm en el LSi (imagen 31). Pleura y pericardio normales. Corazón de tamaño normal. Grandes vasos mediastínicos de calibre y trayecto conservado. Linfonodos mediastínicos e hiliares de tamaño normal. Esqueleto torácico sin lesiones traumáticas ni infiltrativas evidentes.

Impresión diagnóstica:
Pequeños nódulos pulmonares, de naturaleza indeterminada.